TC DE TÓRAX

DESCRIPCIÓN DE HALLAZGOS:
Tráquea y bronquios permeables, de calibre normal. Pequeños nódulos pulmonares derechos menores de 4 mm, sin cambios. No han aparecido otros nódulos. No se observan focos de condensación ni derrame pleural. Grandes vasos del mediastino de trayecto y calibre conservado. Vía venosa con extremo en aurícula derecha. Corazón de tamaño normal. Pericardio sin alteraciones. Linfonodos hiliares y mediastínicos de tamaño normal. No se observan adenopatías supraclaviculares o axilares. No se observan lesiones óseas destructivas. Reservorio de quimioterapia en region pectoral derecha, con extremo distal del cateter en vena cava superior.

IMPRESIÓN:
Pequeños nódulos pulmonares estables en tamaño.